Antecedentes: Cáncer gástrico operado. No se cuenta con tomografías previas.
Hallazgos: Vía aérea principal permeable. No se observa focos de condensación. Tenues opacidades en vidrio esmerilado peribroncovasculares en los lóbulos superiores y periféricas en los lóbulos inferiores. Enfisema centrolobulillar y paraseptal bilateral. Pequeños nódulos de 2 mm en los segmentos anterior de lóbulo superior izquierdo (imagen 59) y basal lateral del lóbulo inferior izquierdo (imagen 99), pudieran corresponder a impactaciones mucosas. Nódulo subpleural de 4 mm en la língula (imagen 101). No se observa derrame pleural. Grandes vasos mediastínicos permeables y de calibre conservado. Placas de ateroma parcialmente calcificadas aórticas y en troncos supraaórticos. Corazón de tamaño normal. Marcapasos en región pectoral izquierda con electrodo con extremo distal en VD. Linfonodos mediastínicos de tamaño normal, algunos calcificados en la región subcarinal. Linfonodos hiliares de hasta 8 mm, también algunos calcificados. Signos de esófago entero anastomosis. Aumento de tamaño del lóbulo tiroideo izquierdo, con algunos nódulos hipodensos. Esqueleto torácico sin lesiones infiltrativas. Acuñamiento anterior de cuerpos vertebrales dorsales medios. Adenopatía retroperitoneal de 14 mm en el eje menor. Quistes renales bilaterales. Signos de hepatectomía parcial.
Impresión diagnóstica: Pequeños nódulos pulmonares izquierdos de naturaleza indeterminada. Opacidades en vidrio esmerilado bilaterales que pueden ser de origen inflamatorio. Enfisema pulmonar. Ateromatosis aórtica y de troncos supraaórticos. Nódulos tiroideos izquierdos.